Informe de TC de tórax
Descripción de hallazgos: Examen técnicamente adecuado, con buena opacificación de la arteria pulmonar y sus ramas. No se observan defectos de llene en el árbol arterial pulmonar compatibles con trombos. Tronco de la arteria pulmonar de 26 mm de diámetro, normal. Corazón de tamaño aumentado, con cámaras cardiacas con relación VD/VI < 1. Grandes vasos mediastínicos de calibre y trayecto normales, con placas de ateromas calcificadas en el arco aórtico y del origen de los vasos supraaórticos. No se observan linfonodos mediastínicos aumentados de tamaño. Superficies pleurales sin alteraciones. Leve derrame pericárdico. Árbol traqueo-bronquial principal permeable. No se observan imágenes de condensación ni nódulos pulmonares de carácter sospechoso. Atelectasias subsegmentarias en el lóbulo inferior izquierdo. Esqueleto torácico sin lesiones traumáticas ni infiltrativas evidentes. Calcificaciones mamarias bilaterales. Nódulo tiroideo derecho hipodenso, de 7 mm.
Impresión diagnóstica: Examen sin evidencias de tromboembolismo pulmonar. Leve derrame pericárdico. Cardiomegalia global. Nódulo tiroideo derecho. Ateromatosis aórtica.